TC de tórax
Hallazgos: Vía aérea central principal permeable. Imágenes de condensación periféricas así como pequeños focos de relleno alveolar y tenues opacidades en vidrio esmerilado de distribución peribroncovascular, que comprometen el aspecto posterior y medial de ambos lóbulos inferiores. Engrosamiento liso de los septos de predominio basal y del plano cisural, lo que puede traducir algún grado de congestión. Bandas atelectásicas bilaterales, mayores en ambos lóbulos inferiores. Grandes vasos mediastínicos de calibre y trayecto conservados. Vía venosa yugular derecha, con extremo distal en vena cava superior. Corazón de tamaño normal. Pericardio fino, sin derrame significativo. Leve derrame pleural derecho y laminar izquierdo. No identifico adenopatías mediastínicas. Esqueleto torácico sin lesiones agresivas evidentes.
Impresión: Imágenes de de condensación, relleno alveolar y vidrio esmerilado en bases pulmonares, que pudieran tener un origen inflamatorio infeccioso. Hemorragia alveolar, parece menos probable. Leve derrame pleural bilateral, mayor la derecha. Algunos signos de congestión pulmonar.